TC de tórax

Hallazgos:
Tráquea y bronquios principales permeables. Pulmones adecuadamente insuflados. No se observan focos de condensación. Pequeñas atelectasias bilaterales en zonas declive que en su mayoría desaparecen con el prono. Nódulo calcificado de 3 mm en segmento ápico posterior del lóbulo superior izquierdo (Imagen 25). Leve enfisema centrolobulillar. Pleura y pericardio normales. Corazón de tamaño normal. Grandes vasos mediastínicos de calibre y trayecto normal. Linfonodos mediastínicos e hiliares de tamaño y aspecto normal. No se observan procesos expansivos en el tórax. En particular no hay evidencias de aumento de tamaño del timo. Esqueleto torácico sin lesiones infiltrativas ni traumáticas evidentes. Posible nódulo tiroideo izquierdo menor de 10 mm.

Impresión:
Enfisema pulmonar leve.